INFORME DE TC DE TÓRAX
HALLAZGOS: Árbol traqueobronquial principal permeable. Masa sólida en mediastino anterior en la región prevascular, polilobulada, que actualmente mide 19 x 57 mm. Ha experimentado discreto aumento de tamaño, lo que es más evidente al comparar con tomografía computada de Diciembre del 2012. Pulmones bien insuflados. No se observan focos de condensación. Grandes vasos mediastínicos de trayecto y calibre conservados. Se observan algunas placas de ateroma calcificado en arco aórtico y troncos supraaórticos. Nódulo pulmonar de 6 mm en segmento basal posterior del lóbulo inferior derecho y opacidad nodular mal definida en el segmento basal posterior del lóbulo inferior izquierdo de 4 mm, sin variaciones significativas respecto a examen previo. No se observa derrame pleural ni neumotórax. Corazón de tamaño normal. No se observa derrame pericárdico. Linfonodos mediastínicos e hiliares de tamaño normal. Suturas metálicas y cambios post quirúrgicos de esófagoenteroanastomosis sin alteraciones. Persisten nódulos tiroideos izquierdos de hasta 14 mm.
IMPRESIÓN DIAGNÓSTICA: Masa mediastínica anterior que puede corresponder a timoma, con leve aumento de tamaño. Nódulos pulmonares bilaterales, estables. Ateromatosis cálcica aórtica y de troncos supraaórticos. Nódulos tiroideos izquierdos.